Hallazgos: Árbol traqueo-bronquial principal permeable. Atelectasia con cambios cicatriciales y bronquiectasias cilíndricas en el LSD. Bronquiectasias cilíndricas en el LID con impactación mucosa. No se observan imágenes de condensación ni nódulos mayores de 4 mm. Superficies pleurales y pericardio sin alteraciones. Corazón de tamaño normal. Grandes vasos mediastínicos de trayecto y calibre normales. Leve ateromatosis aórtica calcificada. No se observan linfonodos mediastínicos aumentados de tamaño. Esqueleto torácico sin lesiones traumáticas ni infiltrativas evidentes.
Impresión: Atelectasia con cambios cicatriciales y bronquiectasias del LSD, posiblemente por TBC antigua. Bronquiectasias en el LID.